Informe de TC de tórax

Hallazgos:
Tráquea y bronquios fuentes permeables. Atelectasia de gran parte del lóbulo superior derecho de aspecto crónico, especialmente de los segmentos apical y posterior, con bronquiectasias cilíndricas y varicosas. También hay algunas bronquiectasias cilíndricas y quísticas en el lóbulo medio y lóbulo superior izquierdo, con impactaciones mucosas distales. Atelectasia parcial de la língula. Densidades nodulares centrolobulillares en língula, segmento superior del lóbulo inferior izquierdo y lóbulo inferior derecho, especialmente en el segmento basal posterior. En este mismo segmento destaca un nódulo cavitado de 11 mm, rodeado de tenue vidrio esmerilado (imagen 159). Nódulo subsólido del 9 mm en el segmento basal lateral del lóbulo inferior derecho, con componente sólido de 7 mm (imagen 245). No se observa focos de condensación. Engrosamientos pleuropulmonares apicales bilaterales. No se observa derrame pleural ni nódulos pleurales. Grandes vasos mediastínicos de calibre normal. Placas de ateroma hipodensas en la aorta descendente. El tronco arterial pulmonar de calibre normal, sin embargo, sus ramas derecha e izquierda están dilatadas. Dilatación de una arteria bronquial que nace en la aorta descendente proximal, a la altura de la arteria pulmonar izquierda, forma un pequeño ovillo que se dirige al lóbulo superior derecho atelectásico y aparentemente se comunica con una arteria intercostal, en su origen mide 2,7 mm. También está dilatada una arteria intercostal superiores derecha que nace casi el mismo nivel y una rama de la arteria subclavia de la pared torácica anterolateral derecha. Corazón de tamaño conservado. No se observa derrame pericárdico. No se observa adenopatías. Nódulos tiroideos bilaterales. Cambios quirúrgicos en la mama derecha. No se observa lesiones óseas destructivas. Leve dilatación de la vía biliar intra y extrahepática, mide 10 mm en el colédoco.

Impresión:
Atelectasia crónica del lóbulo superior derecho. Colaterales sistémicas para el lóbulo superior derecho, según lo descrito. Signos de bronquiolitis bilateral, con predominio en la língula. Nódulo cavitado y nódulo subsólido en lóbulo inferior derecho, de naturaleza indeterminada. Indispensable controlar. Ateromatosis aórtica. Nódulos tiroideos. Leve dilatación de la vía biliar.